Tomografía computada de tórax
Descripción de hallazgos: Tubo endotraqueal con su extremo distal a 5.3 cm. de la carina. No se observa neumomediastino. No se observa hematoma mediastínico. Extenso foco de condensación en el lóbulo inferior izquierdo respetando solo el segmento superior de este lóbulo. También se observan imágenes de relleno alveolar en el lóbulo inferior derecho comprometiendo segmento basal medial y basal posterior y parcialmente los segmentos basal lateral y basal anterior. Opacidades de relleno alveolar parcialmente confluentes en el lóbulo medio y en segmento anterior del lóbulo superior derecho. Sonda enteral avanzada hasta estómago. No se observa neumotórax. No se observa derrame pleural. La tráquea presenta un discreto desplazamiento hacia la derecha de la línea media, sin evidencias categóricas de lesión de esta.